INFORME DE TC DE TÓRAX

DESCRIPCIÓN DE HALLAZGOS:
Árbol traqueo-bronquial principal permeable. Moderado enfisema centrolobulillar y paraseptal de predominio en lóbulos superiores y segmentos superiores de los lóbulos inferiores. Nódulo sólido de 4 mm en el segmento anterior del LSD (imagen 53). Nódulo sólido de 7 mm en el segmento apico posterior del LSI (imagen 46). No se observan imágenes de condensación. Superficies pleurales y pericardio sin alteraciones. Corazón de tamaño normal. Grandes vasos mediastínicos de trayecto y calibre normales. Dilatación de arterias bronquiales. No se observan linfonodos mediastínicos aumentados de tamaño. Esqueleto torácico sin lesiones traumáticas ni infiltrativas evidentes. Aumento de tamaño de la glándula tiroides, con extensión al mediastino superior.

IMPRESIÓN DIAGNÓSTICA:
Nódulos pulmonares de aspecto indeterminado. Controlar. Moderado enfisema pulmonar. Bocio con extensión mediastínica.